HALLAZGOS: Tráquea y bronquios permeables de calibre normal. Extensa condensación en el lóbulo superior derecho que compromete principalmente los segmentos apical y posterior. En el espesor de la condensación se observan focos hipodenso de aspecto necrótico que presenta relace y contraste en su periferia, el mayor de ellos de 4,1 cm. Pequeñas opacidades peri bronquiales en el segmento anterior del lóbulo superior derecho. Moderado derrame pleural bilateral y simétrico. Condensación atelectásica en ambos lóbulos inferiores. Grandes vasos de trayecto y calibre conservado. Ateromatosis aórtica. Vía venosa con extremo en vena cava superior. Corazón de tamaño norma. Pericardio sin alteraciones. Linfonodos mediastínicos e hiliares levemente aumentados de tamaño.
IMPRESIÓN: Extensa condensación en el lóbulo superior derecho. Focos necróticos con el aspecto de abscesos pulmonares. Moderado derrame pleural bilateral. Adenopatías mediastínicas e hiliares reactivas.